ANTECEDENTES CLÍNICOS: Obs tromboembolismo pulmonar.
DESCRIPCIÓN DE HALLAZGOS: En el territorio vascular pulmonar no se observan defectos de llene que sugieran trombos. El tronco de la arteria pulmonar de calibre conservado, mide 29 mm. Corazón de tamaño normal, sin signos sobrecarga derecha. Aorta torácica de calibre conservado. Placas de ateroma en la pared aórtica. Linfonodos hiliares y mediastínicos de tamaño normal. Tráquea y bronquios permeables. Ascenso del hemidiafragma izquierdo. Focos de condensación bilaterales, peribroncovasculares y periféricos, algunos de ellos nodulares, de límites mal definidos y que predominan en los lóbulos inferiores. No se observan nódulos sospechosos. Superficies pleurales normales. Fractura del cuerpo esternal desplazada y con aumento de partes blandas adyacentes. Quiste renal derecho.
IMPRESIÓN: Examen sin hallazgos sugerentes de tromboembolismo pulmonar o sobrecarga derecha. Opacidades de relleno alveolar bilaterales sugerente un compromiso infeccioso. Fractura del cuerpo esternal.